Hallazgos: Árbol traqueo-bronquial principal permeable. Aumento de grosor de las paredes bronquiales en forma bilateral. No se observa focos de condensación ni signos sugerentes de enfermedad pulmonar difusa. No se observa nódulos pulmonares sospechosos. Tenue patrón en mosaico pulmonar en los lóbulos inferiores, que se acentúa levemente en cortes en espiración. No se observa derrame pleural ni neumotórax. Grandes vasos mediastínicos de trayecto y calibre normales. Calcificaciones de la aorta torácica No se observan adenopatías mediastínicas. Linfonodos axilares derechos de hasta 18 mm, inespecíficos. Corazón de tamaño normal. Pequeña hernia diafragmática posterior derecha con contenido adiposo.
Impresión diagnóstica: Algunos signos de bronquiolitis constrictiva. Ateromatosis aórtica.